Tomografía computada de tórax

Hallazgos:
Árbol tráqueo bronquial principal permeable. No se observa focos de condensación ni nódulos de aspecto sospechoso. Mínimo enfisema paraseptal apical izquierdo. Patrón reticular fino, mayor en lóbulos inferiores y de predominio periférico, asociado a algunas bronquiolectasias por tracción. No se observa panalización. Grandes vasos mediastínicos de calibre normal. Cámaras cardíacas de tamaño normal. No se observa derrame pleural ni pericárdico. Linfonodos mediastínicos de tamaño normal. Esqueleto óseo sin alteraciones relevantes. Pequeña hernia hiatal por deslizamiento. Leve aumento de tamaño de la glándula tiroides.

Impresión diagnóstica:
Signos de enfermedad pulmonar intersticial leve, con fibrosis, con patrón de posible UIP.